ANTECEDENTES CLÍNICOS: Paciente con antecedentes de vasculitis de Churg - Strauss, se sospecha reactivación.
HALLAZGOS: Árbol traqueobronquial principal permeable, con engrosamiento bronquial difuso y múltiples focos de impactación mucosa de bronquios dentarios y subsegmentarios bilaterales, con mayor compromiso a derecha. Opacidades en vidrio esmerilado peribroncovasculares los segmentos superior y basal medial del lóbulo inferior derecho y en la periferia de la língula. Discretas opacidades micronodulares centrolobulillares de predominio en lóbulo superior izquierdo. No se identifica focos de condensación, derrame pleural ni neumotórax. Como variante anatómica se identifica una cisura accesoria que separa la língula del resto del lóbulo superior izquierdo, otra cisura accesoria separa el segmento superior del lóbulo inferior derecho del resto. Corazón de tamaño normal. No se evidencia derrame pericárdico. Grandes vasos mediastínicos de calibre y trayecto normal. No se evidencia adenopatías mediastínicas. En ventana ósea no se evidencia lesiones traumáticas ni destructivas.
IMPRESIÓN: Signos inflamatorios de la vía aérea bilaterales, asociados a foco de vidrio esmerilado en lóbulo inferior derecho y língula, que son concordantes con diagnóstico de referencia de reactivación de Churg Strauss.